Tomografía computada de tórax
Hallazgos: Examen técnicamente adecuado, con buena opacificación de la arteria pulmonar y sus ramas. No se observan defectos de llene en el árbol arterial pulmonar compatibles con trombos. Tronco de la arteria pulmonar de 28 mm de diámetro. Cámaras cardiacas de tamaño conservado, con relación VD/VI < 1. No se observa derrame pericárdico. Calcificaciones coronarias. Grandes vasos mediastínicos de trayecto y calibre habitual. Ateromatosis parcialmente calcificada de aorta y vasos supraaórticos. Catéter venoso subclavio derecho con extremo distal en vena cava superior. No se observan linfonodos mediastínicos aumentados de tamaño. Leve derrame pleural bilateral, de mayor cuantía que en estudio previo. Árbol traqueo-bronquial principal permeable, con escasas secreciones traqueales. Tubo traqueal con extremo distal a 27 mm de la carina. El compromiso pulmonar bilateral es de similar distribución y extensión, sin embargo actualmente corresponde en su gran mayoría a condensaciones, que predominan en lóbulo medio, segmento lingular y ambos lóbulos inferiores. Estos hallazgos se asocian a dilatación bronquial, de similar magnitud. Enfisema paraseptal leve y trazas de enfisema centroacinar, sin cambios. Esqueleto torácico sin lesiones de aspecto agresivo. Nefrolitiasis izquierda no obstructiva y lesión renal derecha, posiblemente quística, con finas calcificaciones parietales, sin cambios. Vesícula biliar con contenido denso, que puede corresponder a barro biliar. Sonda enteral con extremo distal infradiafragmático.
Impresión: Examen sin evidencias de tromboembolismo pulmonar. Compromiso pulmonar bilateral de similar extensión, con predominio actual de condensaciones. Leve derrame pleural bilateral, de leve mayor cuantía. Contenido denso vesicular, que puede corresponder a barro biliar. Resto del estudio sin cambios.